INFORME DE TC DE TÓRAX
Antecedentes clínicos: Nefrectomía radical izquierda. Se compara con exámenes previos, el último del 16-03-2019. Hallazgos Árbol traqueo-bronquial principal permeable. Pequeño nódulo traqueal posterior de 4 mm, sin cambios respecto a estudio previo. No se observa foco de condensación. Nódulo calcificado de 2 mm en el segmento basal posterior del lóbulo inferior izquierdo (imagen 218), benigno. No han aparecido nódulos pulmonares. No se observa derrame pleural. Corazón de tamaño normal. Superficie pericárdica sin alteraciones. Plano valvular aórtico con calcificaciones. Grandes vasos mediastínicos de calibre conservado. Pequeñas placas de ateroma calcificadas en la aorta descendente. No se observa adenopatías mediastínicas ni axilares. En el esqueleto torácico no se observa lesiones óseas destructivas.
IMPRESIÓN DIAGNÓSTICA: Sin hallazgos de diseminación torácica de primario conocido. Nódulo traqueal posterior sin cambios. Ateromatosis aórtica.